Informe de TC de tórax

Hallazgos:
Vía aérea central permeable. No se observa focos de condensación categóricos. Nódulo sólido de 5 mm en el segmento lateral del lóbulo inferior derecho, ya descrito en tomografía previa. Derrame pleural severo a izquierda, de morfología que sugiere loculación, no totalmente caracterizable en este estudio sin contraste. Derrame pericárdico leve. Corazón de tamaño normal. Placas ateromatosas calcificadas en la aorta ascendente, arco aórtico, aorta ascendente y en vasos supraaórticos. Resto de grandes vasos mediastínicos sin alteraciones. Adenopatías paratraqueales derechas e izquierdas de hasta 13 mm. En el cuerpo vertebral de T10, se observa una lesión lítica, de límites bien definidos, que no compromete la cortical, indeterminada.

Impresión:
Derrame pleural severo a izquierda, no totalmente caracterizable este estudio sin contraste. Nódulo pulmonar derecho sólido 5 mm, conocido. Derrame pericárdico leve. Adenopatías mediastínicas. Imagen lítica en cuerpo vertebral de T10, indeterminada. Ateromatosis aórtica y de vasos supraaórticos.